Hallazgos:
Vía aérea principal permeable. No se observa focos de condensación. Atelectasias subsegmentarias en lóbulo medio y lóbulos inferiores. No se observa derrame pleural ni neumotórax. Grandes vasos mediastínicos de calibre conservado, con extensas placas de ateroma parietales aórticas y en troncos supraaórticos, de predominio hipodenso y de superficie irregular, especialmente en arco y aorta descendente. Corazón de tamaño conservado. Calcificaciones en plano valvular mitral. Calcificaciones en arterias coronarias, con signos de revascularización miocárdica. Linfonodos mediastínicos de tamaño normal. Pequeña hernia hiatal por deslizamiento. Tiroides aumentada de tamaño con imágenes nodulares hipodensas bilaterales. Alambres de cerclaje esternales, impresionan continuos. Catéter venoso derecho con extremo en aurícula derecha.

Impresión:
Ateromatosis cálcica aórtica, de troncos supraaórticos y arterias coronarias, con placas de aspecto vulnerable en arco aórtico y aorta descendente. Bocio nodular.